Tomografía computada de tórax
Hallazgos: Examen con artefacto de movimiento e hipoinsuflación, en estas condiciones. Árbol traqueo-bronquial principal permeable. Moderado derrame pleural bilateral, asociado a atelectasias pasivas de ambos lóbulos inferiores. No se identifican condensaciones ni nódulos sospechosos. Corazón de tamaño normal. Pericardio sin alteraciones. Grandes vasos mediastínicos de trayecto y calibre normales. No se observan linfonodos mediastínicos aumentados de tamaño. Esqueleto torácico sin lesiones de aspecto agresivo. Dilatación y ocupación por contenido con densidad de agua del esófago. Enfisema de las partes blandas torácica anteroinferior.
Impresión diagnóstica: Moderado derrame pleural bilateral. Enfisema de las partes blandas torácica antero-inferior.